TC de tórax

Antecedentes:
Cáncer gástrico recidivado, se compara con examen de septiembre de 2018.

Descripción de hallazgos:
Vía aérea principal permeable. No se observa condensaciones ni nódulos pulmonares. Superficie pleural lisa, sin derrame. Grandes vasos mediastínicos permeables y de calibre normal. Reservorio de quimioterapia pectoral derecho, con extremo de catéter en la unión cavo atrial. Corazón de tamaño normal, no se observa derrame pericárdico. Linfonodos mediastínicos normales. Anastomosis esófago - enteral, sin masas adyacentes. No se observa lesiones óseas infiltrativas.

Impresión diagnóstica:
Sin evidencia de diseminación secundaria.